Hallazgos:
Se logra adecuado contraste a nivel de arteria pulmonar y ramas segmentarias. No se observan defectos de llene sugerentes de trombos. Arteria pulmonar a nivel de la bifurcación de calibre normal. Cámaras cardiacas de tamaño normal, sin desviación de septo y con relación VD/VI menor a 1. Árbol tráqueo-bronquial principal permeable. Grandes vasos mediastínicos de trayecto y calibre normal. Condensación y atelectasias de los segmentos basal posterior y basal lateral bilateral. Atelectasias subsegmentarias en segmento superior de ambos lóbulos inferiores. Derrame pleural bilateral leve, mayor a izquierda. No se observa linfonodos mediastínicos aumentados de tamaño. No se observan lesiones óseas traumáticas ni destructivas.

Impresión diagnóstica:
Examen sin evidencias de Tromboembolismo pulmonar. Derrame pleural bilateral leve. Atelectasias bibasales.